Tomografía computada de tórax
Hallazgos: Árbol tráqueo-bronquial principal permeable. Grandes vasos mediastínicos de trayecto y calibre normal. El tronco de la arteria pulmonar mide 27 mm, la aorta ascendente 36 mm y la descendente 28 mm. Pulmones bien insuflados, sin imágenes de condensación. El nódulo sólido de 5 mm en el segmento basal lateral del LII se mantiene sin cambios. No se observa derrame pleural ni pericardico. Linfonodo paratraqual derecho de 12 mm descrito en el examen previo sin cambios. El resto de los linfonodos sin alteraciones. Corazón de tamaño normal. Calcificaciones parietales de la aorta torácica. Esqueleto torácico sin alteraciones.
Impresión: Control de nódulo pulmonar sin cambios respecto a examen previo. Ateromatosis aortica.